TC de tórax

Hallazgos:
Moderado ascenso del hemidiafragma derecho. Vía aérea principal permeable. Derrame pleural bilateral moderado, algo mayor a izquierda. Atelectasia de gran parte de los lóbulos inferiores. Focos en vidrio esmerilado de los lóbulos superiores, de distribución en parche y de predominio periférico, especialmente a derecha. No se observa neumotórax. Grandes vasos mediastínicos permeables. Corazón de tamaño normal. Calcificaciones en el plano valvular aórtico. Placas de ateroma hipodensas aórticas y en troncos supraaórticos, algunas de superficie irregular en el arco aórtico y aorta descendente torácica. Linfonodos mediastínicos de tamaño normal. Algunos linfonodos hiliares derechos calcificados. Sonda enteral avanzada a abdomen. Signos de esófago - entero anastomosis, con leve cantidad de líquido perianastomótico. Catéter central derecho con extremo distal en vena cava superior.

Impresión diagnóstica:
Derrame pleural moderado bilateral. Atelectasias bibasales. Focos en vidrio esmerilado en los lóbulos superiores, que pueden ser de origen inflamatorio. Ateromatosis aórtica y de troncos supraaórticos.